TOMOGRAFÍA COMPUTADA DE TÓRAX

HALLAZGOS:
Tráquea y bronquios principales permeables. Pulmones de volumen normal, con una alteración difusa caracterizada por opacidad en vidrio esmerilado y reticular fina, de predominio periférico y basal pero con respeto subpleural y de los senos costofrénicos, se asocia a bronquiectasias y bronquioloectasia por tracción, sin presentar panalización. Con respecto a estudio previo disponible no observo variaciones significativas de este compromiso descrito. El esófago torácico se presenta moderadamente dilatado. Corazón y vasos mediastínicos de calibre normal, no observo derrame pleural ni pericárdico. La aorta torácica presenta una mínima estenosis a nivel del istmo, sin presencia de colaterales. Ganglios mediastínicos de hasta 10 mm en ubicación subaórtica y paratraqueal.

IMPRESIÓN:
Control de enfermedad pulmonar difusa fibrosa de patrón no consistente con UIP y características concordantes con NSP fibrosa. Pseudo coartación de la aorta torácica.